TC de tórax
Descripción de hallazgos: Árbol tráqueo-bronquial principal permeable. Pulmones adecuadamente insuflados. No se observan focos de condensación ni nódulos sospechosos. No se observa derrame pleural ni neumotórax. Corazón de tamaño normal, sin derrame pericárdico. Cambios postquirúrgicos de revascularización miocárdica. Calcificaciones parietales coronarias. Grandes vasos mediastínicos de calibres y trayectos conservados. Arteria vertebral izquierda nace de del arco aórtico como variante anatómica. Ateromatosis aórtica y de vasos supraaórticos. No se observan linfonodos mediastínicos ni hiliares aumentados de tamaño. Esqueleto torácico sin lesiones de aspecto agresivo ni traumáticas. Alambres de esternotomía alineados y continuos.
Impresión diagnóstica: Ateromatosis aórtica, supraaórtica y coronaria.